Tomografía computada de tórax

Hallazgos:
Se obtiene contraste adecuado de la arteria pulmonar y sus ramas. Tronco de la arteria pulmonar de calibre normal. No se observa defectos de llene sugerentes de trombo hasta ramas segmentarias. Aorta torácica de calibre normal. Ramas supraaórticas de trayecto y calibre normal. Cámaras cardíacas de tamaño normal. Relación ventrículo derecho-ventrículo izquierdo menor a 1. El árbol traqueo bronquial principal se observa permeable. No se observa linfonodos mediastínicos aumentados de tamaño. Finas bandas atelectásicas subsegmentarias en el lóbulo inferior derecho. Pequeños nódulos menores de 3 mm de diámetro en el lóbulo inferior derecho.

Impresión diagnóstica:
Examen negativo para tromboembolismo pulmonar, Pequeño nódulo de naturaleza indeterminada en el lóbulo inferior derecho.